Tomografía computada de tórax

Hallazgos:
Árbol traqueo-bronquial principal permeable. Pulmones sin imágenes de condensación ni nódulos sospechosos. Quiste pulmonar en el segmento anterior de LSD de 8 mm, inespecífico. Superficies pleurales y pericardio sin alteraciones. Corazón de tamaño normal. Calcificaciones coronarias. Grandes vasos mediastínicos de trayecto y calibre normales. Ateromatosis calcificada del cayado aórtico y vasos supraaórticos. No se observan linfonodos mediastínicos aumentados de tamaño. Nódulos tiroideos hipodensos bilaterales, el mayor de 17 mm, ubicado en el lóbulo izquierdo Esqueleto torácico sin lesiones destructivas. En el lóbulo hepático izquierdo se identifica quiste simple de 10 mm.

Impresión:
Arteromatosis aórtica, coronaria y de vasos supraaórticos. Nódulos tiroideos bilaterales, que pueden ser mejor caracterizados con ecografía.